DESCRIPCIÓN DE HALLAZGOS: Válvula protésica aórtica y prótesis de aorta ascendente con reimplante de arterias coronarias y puente aorto-coronario para descendente anterior, los que se encuentran permeables, sin cambios significativos respecto a estudio previo. No se observa imágenes parietales aórticas espontáneamente hiperdensas ni filtraciones de medio de contraste a nivel protésico. El lúmen de la prótesis mide 33 mm. Persiste flap de disección desde el arco aórtico hasta arteria iliaca común izquierda, con varios puntos de reentrada además del segundo flap de disección en el lumen verdadero en la aorta descendente torácica a la altura de la desembocadura de la vena cava inferior. Ha aparecido, respecto a estudio previo un tercer flap de disección, que nace en el lumen falso, inmediatamente después de la raíz de la carótida izquierda, y junto con el flap antiguo forma un segundo lumen falso que además se comunica con el lumen falso de la segunda disección a la altura de la aorta descendente, formado 3 lúmenes principales, los cuales se encuentran permeables, siendo el lumen falso antiguo el de mayor calibre, comprimiendo a los otros dos. El Segundo lumen falso se encuentra parcialmente trombosado en la aorta infrarrenal, inmediatamente superior a la división de las ilíacas. El calibre de la aorta se encuentra aumentado respecto a estudio previo, actualmente mide 60 mm a nivel de la aorta abdominal infrarrenal (previamente 47 mm en 2013), presenta aumento de atenuación del tejido adiposo periaórtico. Los troncos supraaórticos, el tronco celíaco, las arterias mesentéricas superior e inferior y la arteria renal derecha se originan del lumen verdadero, mientras que la arteria renal izquierda nace del lumen falso. La arteria vertebral izquierda nace del arco aórtico desde el lumen verdadero. Se identifica mínima extensión dependiente del flap nuevo hacia la arteria mesentérica superior No se observa extensión del flap de disección al resto de las ramas principales antes mencionadas. El tronco de la arteria pulmonar es de calibre normal. Vía aérea principal permeable. Atelectasias basales derechas y lobar parcial inferior izquierda. Leve derrame pleural izquierdo. No se observa neumotórax. Corazón de tamaño conservado. Signos de hipertrofia ventricular izquierda, sin cambios. Suturas metálicas de esternotomía continuas. Hígado de forma, tamaño y densidad normales. No se observan lesiones focales. Venas hepáticas y vena porta permeables, de calibre normal. Vía biliar intra y extrahepática de calibre normal. Vesícula biliar moderadamente distendida, de pared fina. Páncreas, bazo, glándulas suprarrenales sin alteraciones. Riñones de forma, tamaño y grosor parenquimatoso normales. No hay signos de nefrolitiasis, hidronefrosis ni colecciones perirrenales. Leve menor realce del riñón izquierdo en fases arterial y portal que su contralateral, homogenizándose en fase tardía, sin cambios.. Uréteres de trayecto y calibre normal, sin cálculos. Vejiga distendida, de pared fina y contenido homogéneo, sin cálculos. Próstata de tamaño normal. Estómago poco distendido. Intestino delgado y marco cólico de disposición y calibre normal. Apéndice vermiforme de calibre conservado, mide 4 mm, sin cambios en la atenuación del tejido adiposo periapendicular, presenta un apendicolito en su tercio medio. No se observa líquido libre intraabdominal ni linfonodos retroperitoneales mayores a 10 mm. Expansión del canal raquídeo a nivel sacro compatible con ectasia dural, sin cambios..
IMPRESIÓN DIAGNÓSTICA: Disección aórtica crónica tipo A y disección en lumen verdadero a nivel de aorta descendente torácica con aparición de nuevo flap del lumen falso Tipo B que se extiende hasta la aorta abdominal infrarenal Dilatación aórtica con diámetro máximo en aorta abdominal infrarrenal de mayor cuantía que en estudio previo, asociado a aumento de atenuación del tejido adiposo periaórtico, lo que puede traducir signos de ruptura inminente. Atelectasias segmentaria basal derecha y lobar parcial inferior izquierda. Leve derrame pleural izquierdo. Resto del examen sin cambios significativos.